Informe de TC de tórax

Descripción de hallazgos:
Árbol traqueo-bronquial principal permeable. Bronquiectasias cilíndricas distales en la língula. Pulmones adecuadamente insuflados, sin imágenes de condensación. Nódulos sólidos pulmonares en el segmento apical del LID y lingular, ambos sólidos, de 5 mm de diámetro (I: 165 y 179) y cisural derecho de 6 mm de diámetro (I:135), de aspecto indeterminado. Atelectasia subsegmentaria en el segmento lingular inferior. Superficies pleurales y pericardio sin alteraciones. Corazón de tamaño normal. Grandes vasos mediastínicos de trayecto normal. El tronco de la arteria pulmonar mide hasta 32 mm. Pequeñas placas de ateroma calcificadas en arterias coronarias, arco aórtico y en la raíz del tronco braquicefálico y arteria subclavia izquierda. Calcificaciones en la válvula mitral. No se observan linfonodos mediastínicos aumentados de tamaño. Esqueleto torácico sin lesiones traumáticas ni infiltrativas evidentes. Nódulo tiroideo izquierdo, hipodenso respecto al parénquima tiroideo, de 7 mm de diámetro. En imágenes abdominales superiores se identifican al cálculos vesiculares de 11 mm de diámetro aproximadamente.

Impresión:
Nódulos pulmonares de aspecto indeterminado. Signos de hipertensión pulmonar. Ateromatosis cálcica aortocoronaria. Bronquiectasias de la língula. Nódulo tiroideo izquierdo. Colelitiasis.